HALLAZGOS:
Árbol tráqueo-bronquial principal permeable. Grandes vasos mediastínicos de trayecto y calibre normal. Pequeños nodulos pulmonares sin cambios con respecto a examenes previos. No se observa derrame pleural. No se observa linfonodos mediastínicos aumentados de tamaño. Corazón de tamaño normal.

IMPRESIÓN:
Sin evidencias de diseminación intratorácica de su enfermedad de base. Pequeños nódulos pulmonares de aspecto benigno (estables en mas de dos años de seguimiento).